Informe de TC de tórax

Hallazgos:
Examen técnicamente adecuado, con buena opacificación de la arteria pulmonar y sus ramas. Se observan algunos defectos de llene central de ramas subsegmentarias de la arteria pulmonar para los segmentos basal medial, basal posterior y basal lateral derechos y el segmento basal ántero-medial y língula inferior izquierdos. El tronco de la arteria pulmonar mide 26 mm de diámetro. Cámaras cardíacas de tamaño conservado, con relación VD-VI menor a uno. Grandes vasos mediastínicos sin alteraciones. No se observan linfonodos mediastínicos aumentados de tamaño. Superficies pleurales y pericardio sin alteraciones. Árbol tráqueo-bronquial principal permeable. Atelectasias subsegmentarias bibasales. No se observan nódulos sospechosos. Esqueleto torácico sin lesiones traumáticas ni infiltrativas evidentes.

Impresión diagnóstica:
Tromboembolismo pulmonar subsegmentario bilateral de aspecto agudo, sin signos de sobrecarga ventricular.